TC de tórax

Descripción de hallazgos:
Árbol traqueo bronquial principal permeable. Ya no es visible la lesión mixta, principalmente en vidrio esmerilado que esta ubicada en el lóbulo superior izquierdo y en su lugar se observa material radio opaco de sutura y una banda cicatricial de aspecto post quirúrgico. Persisten varios nódulos pulmonares no calcificados, uno de 3 mm en la periferia de segmento posterior del lóbulo superior derecho, uno de similar tamaño adosado a la pleura en el segmento superior del lóbulo inferior derecho y otro de 3,5 mm periférico adosado a la pleural en el segmento lateral basal del lóbulo inferior izquierdo, estos y otras pequeñas opacidades nodulares de menor tamaño no han presentado variaciones significativas respecto a estudio previo. Fina banda densa en el segmento anterior del lóbulo inferior izquierdo. No hay derrame pleural. En el mediastino no se observa adenopatías. La aorta toracica es de calibre normal presentando placas ateromatosas mixtas en el arco. La arteria pulmonar de calibre normal. Corazón de tamaño normal. Calcificaciones finas en plano valvular aórtico. No hay alteraciones peri cárdicas.

Impresión diagnóstica:
Pequeños nódulos pulmonares de aspecto tomográfico indeterminado, estables. Cambios post quirúrgicos en el lóbulo superior izquierdo. Ateromatosis aórtica, asociado a algún grado de esclerosis valvular.